Informe de TC de tórax
Descripción de hallazgos: Examen técnicamente adecuado, con buena opacificación de la arteria pulmonar y sus ramas. No se observan defectos de llene en el árbol arterial pulmonar compatibles con trombos. Tronco de la arteria pulmonar de 31 mm de diámetro. Cámaras cardíacas de tamaño conservado, con relación VD/VI < 1 Grandes vasos mediastínicos sin alteraciones. No se observan linfonodos mediastínicos aumentado de tamaño. Superficies pleurales y pericardio sin alteraciones. Árbol traqueo-bronquial principal permeable. Atelectasias parciales de ambos lóbulos inferiores y pequeña opacidad atelectásica en el segmento posterior del lóbulo superior derecho. No se identifican nódulos pulmonares sospechosos. Esqueleto torácico sin lesiones traumáticas ni infiltrativas.
Impresión diagnóstica: Examen sin evidencia de tromboembolismo pulmonar. Dilatación del tronco de la arteria pulmonar. Atelectasias bilaterales, mayor de los lóbulos inferiores.